Tomografía computada de tórax
Hallazgos: Árbol traqueo-bronquial principal permeable. Focos de relleno alveolar en ambos lóbulos superiores, lóbulo medio y segmento superior de la língula, con lesiones cavitadas confluentes hacia los ápices de 8cm a derecha y 4 cm a izquierda.. Pequeños nódulos sólidos no habitada de distribución aleatoria, predominantemente hacia los lóbulos superiores. Bronquiectasias bilaterales de predominio en lobulos superiores. Bandas atelectásicas subsegmentarias en ambas bases, língula y lóbulo medio. No se observa derrame pleural ni neumotórax. Corazón de tamaño normal. Grandes vasos mediastínicos de trayecto y calibre normales, con placas de ateromas calcificadas en el arco aórtico y en las arterias coronarias. Linfonodos hiliares, subcarinales y paratraqueales de hasta 10 mm. Esqueleto torácico sin lesiones traumáticas ni infiltrativas evidentes.
Impresión: Focos de condensación y nódulos cavitados en ambos campos pulmonares con imágenes cavitadas apicales considerar Mycobacterias. Ateromatosis aortocoronaria.